TOMOGRAFÍA COMPUTADA DE TÓRAX

DESCRIPCIÓN DE HALLAZGOS:
Examen técnicamente adecuado, con adecuada opacificación de la arteria pulmonar y sus ramas. No se observan defectos de llene compatibles con trombos en las ramas de la arteria pulmonar. Tronco de la arteria pulmonar de 29 mm de diámetro. Corazón de tamaño conservado, con relación VD/VI < 1. Persiste minimo liquido pericárdico. Ha aparecido leve derrame pleural izquierdo y mínimo derrame pleural derecho. Tráquea y bronquios principales permeables. Ha aparecido una atelectasia parcial en el lóbulo inferior izquierdo. Persisten las opacidades nodulares centrolobulillares de predominio superior y han disminuido las opacidades en vidrio esmerilado bilaterales y el engrosamiento bronquial. Catéter venoso central derecho con extremo distal insinuado en aurícula derecha. El resto del examen no presenta cambios significativos.

IMPRESIÓN:
Examen sin evidencia de tromboembolismo pulmonar. Derrame pleural bilateral, leve a izquierda y mínimo a dercha. Atelectasia parcial del lóbulo inferior izquierdo